Informe de TC de tórax
Descripción de hallazgos: Árbol tráqueo bronquial principal permeable. Corazón de tamaño normal. No se identifica derrame pericárdico. Aorta y ramas supra aórticas principales permeables, de calibre conservado. Algunas placas de ateroma calcificadas en cayado aórtico y aorta descendente. No identifico adenopatías mediastínicas. Focos de leve enfisema paraseptal a nivel apical bilateral. En forma bilateral se identifican al menos nueve nódulos sólidos bilaterales, a derecha el mayor ellos mide 5 mm y se ubica en el segmento anterior del lóbulo inferior y a izquierda se ubica en el segmento basal posterior del lóbulo inferior y mide 5,5 mm. Atelectasias finas lineales bi basales. No observo focos de condensación. No observo derrame pleural ni neumotórax.
Impresión: Pequeños nódulos sólidos bilaterales de naturaleza indeterminada. Enfisema paraseptal leve Atelectasias subsegmentarias bibasales.